Hallazgos:
Tráquea y bronquios principales permeables. Pequeño granuloma calcificado adyacente a la cisura mayor a derecha. El nódulo visible en examen anterior aparentemente ha aumentado, pero impresiona corresponder a un tapón mucoso, el lumen de bronquio dilatado a este nivel. En el segmento anteromedial del lóbulo inferior izquierdo se aprecia una pequeña opacidad nodular que era visible también en exámenes previos y no presenta cambios. No se han agregado nódulos pulmonares. En el mediastino los grandes vasos tienen configuración y calibre normal. No se observan linfonodos hiliares o mediastínicos aumentados de tamaño. Catéter de quimioterapia en vena cava.

Impresión diagnóstica:
Examen sin cambios significativos al comparar con estudios previos.